Hallazgos:
Se obtiene contraste adecuado de las arterias pulmonares y sus ramas. No se observa defecto de llene sugerente de trombo. Ganglios calcificados en el hilio derecho. Cámaras cardíacas de tamaño dentro de rangos normales. Relación ventrículo derecho ventrículo izquierdo menor a 1. Pulmones hipoinsuflados. No se observa focos de condensación. El árbol traqueo bronquial principal se observa permeable. Espondilosis dorsal. Pequeño nódulo de 5 mm. de diámetro en el segmento basal lateral del lóbulo inferior derecho.